Hallazgos:
Se observa un conglomerado de bronquiectasias quísticas y varicosas en el segmento ápico posterior del lóbulo superior izquierdo, con condensación del parénquima adyacente. También se observa algunos nódulos calcificados y tractos densos de aspecto residual en este segmento. Bronquiectasias cilíndricas en el segmento anterior del lóbulo superior izquierdo. Bronquiectasias cilíndricas y varicosas en el lóbulo medio, el cual se observa disminuido de volumen y con algunas bandas densas de aspecto residual. Abundantes placas calcificadas en las paredes aórticas. Calcificaciones en arterias coronarias. Cámara cardíaca de tamaño normal. No se observa linfonodos mediastínicos aumentados de tamaño. No se observa derrame pleural.

Impresión:
Bronquiectasias en los segmentos mencionados. Ateromatosis calcica aórtica y coronaria.